Antecedentes: Ca de Recto. Control post ciclo XII QT. Se cuenta con estudio de Marzo 2020 Hallazgos Árbol traqueo bronquial principal permeable Pulmones adecuadamente insuflados, no se observan focos de condensación. Nódulos de 3 mm en los segmentos medial del lóbulo medio, superior del lóbulo inferior derecho y basal anteromedial del lóbulo inferior izquierdo (220, 239 y 318, serie 3) y de 2 mm en los segmentos anterior del lóbulo superior izquierdo (103), apicoposterior del lóbulo superior izquierdo (172) y basal lateral del lóbulo inferior derecho (305). Estos nódulos están de igual tamaño o más pequeños que en examen previo. No se observa nuevos nódulos. Trazas de enfisema pulmonar centroacinar. Superficies pleurales y pericardio sin alteraciones Corazón de tamaño normal. Calcificaciones en arterias coronarios. Grandes vasos mediastínicos de calibre y trayecto normales. Placas de ateroma no calcificadas y calcificadas aórticas. No se observan linfonodos mediastínicos aumentados de tamaño Reservorio de quimioterapia subcutáneo en región pectoral derecha, con extremo de catéter en vena cava superior. Lesión osteolítica de bordes mal definidos que compromete la glenoides y el ángulo lateral de la escápula derecha, con componente vascularizado de partes blandas asociado.

IMPRESIÓN DIAGNÓSTICA:
Lesión osteolítica de aspecto agresivo escapular derecha, puede corresponder a implante secundario. Pequeños nódulos pulmonares bilaterales de naturaleza indeterminada, en su mayoría de menor tamaño. Ateromatosis aortocoronaria.